Informe de TC de tórax
Hallazgos: Vía aérea central permeable. Estabilidad del tamaño de los nódulos sólidos bilaterales, en particular el de mayor tamaño ubicado en el segmento basal posterior del LID mide 7 mm, sin cambios. Pequeña lesión quística bilobulada en el segmento superior del LID (imagen 188) actualmente presenta un engrosamiento nodular de su pared posterior que mide aproximadamente 7 mm. Restantes lesiones quísticas aéreas pulmonares sin cambios. Superficies pleurales y pericardio sin alteraciones. Corazón de tamaño normal. Calcificaciones en arterias coronarias, stent en DA. Secuela de infarto septoapical del VI, actualmente con trombo intracavitario apical del VI de 17 x 12 mm, no visible en estudio previo. Grandes vasos mediastínicos de calibre y trayecto conservados. Calcificaciones parietales aórticas. No se observa adenopatías mediastínicas. Reservorio de quimioterapia en región pectoral derecha, con extremo distal en vena cava superior, sin cambios. No se identifica lesiones óseas destructivas.
Impresión diagnóstica: Trombo intracavitario en el ápex del VI, como complicación de infarto conocido. Aparición de pequeño engrosamiento nodular parietal en lesión quística del LID. Nódulos sólidos pulmonares bilaterales estables. Resto sin cambios.